Tomografía computada de tórax
Descripción de hallazgos: Árbol traqueo-bronquial principal permeable. Pulmones sin imágenes de condensación. Numerosos nódulos pulmonares bilaterales, muchos de ellos de mayor tamaño respecto a estudio anterior (p.ej. en lóbulo superior derecho imágenes 79, 92, 123, 130, 144, 148, 156, 166, 181; en lóbulo inferior derecho 176, 270; en lóbulo superio izquierdo 97, 121, 125; en língula 186; en lóbulo inferior izquierdo 207, 264, 294 y 305, estos últimos los de mayor tamaño y que alcanzan los 10 mm). Han aparecido y se han hecho evidentes pequeños nuevos nódulos, a modo ejemplo en segmento anterior del lóbulo superior derecho (imagen 110), en segmento ápico posterior de lóbulo superior derecho (imagen 57). Bandas atelectásicas en el lóbulo inferior izquierdo. Leve enfisema centrolobulillar bilateral. Superficies pleurales y pericardio sin alteraciones. Corazón de tamaño normal. Leve dilatación de arterias bronquiales, sin cambios. Grandes vasos mediastínicos sin variaciones. Ateromatosis mixta aórtica. No se observan linfonodos mediastínicos aumentados de tamaño. Esqueleto torácico sin lesiones infiltrativas. Cambios degenerativos de la columna dorsal. Secuela de fractura consolidada de un arco costal anterior derecho. Reservorio de quimioterapia pectoral derecho, con extremo del catéter en la vena cava superior. Pequeño nódulo hipodenso tiroideo derecho, sin cambios. Hernia diafragmática posterior izquierda con contenido adiposo, sin signos de complicación.
Impresión: Pequeños nódulos pulmonares bilaterales, muchos de mayor tamaño que en el estudio anterior. Han aparecido pequeños nuevos nódulos pulmonares. Enfisema pulmonar leve. Ateromatosis aórtica.